TC de tórax

Hallazgos:
Árbol traqueobronquial principal permeable. Nódulo pulmonar sólido en el segmento superior del lóbulo inferior derecho (imagen 112) de 5 mm, sin variación. No han aparecido otros nódulos pulmonares. Se han resuelto las áreas en vidrio esmerilado del LID. No se observan focos de condensación. Trazas de enfisema centrilobular sin cambios. Sin derrame pleural ni engrosamientos pleurales. Grandes vasos mediastínicos de trayecto y calibre habitual. Corazón de tamaño normal, sin derrame pericárdico. No han aparecido adenopatías en el mediastino. Esqueleto óseo torácico sin lesiones de aspecto agresivo. Reservorio de quimioterapia en hemitórax derecho con catéter venoso central yugular derecho con extremo distal en vena cava superior.

Impresión diagnóstica:
Nódulo pulmonar en el lóbulo inferior derecho sin variaciones tamaño y morfología.